Tomografía computada de tórax

Hallazgos:
Árbol traqueo-bronquial principal permeable. No se observa nódulos de mayores de 4mm. Superficies pleurales y pericardio sin alteraciones. Corazón de tamaño normal. Grandes vasos mediastínicos de trayecto y calibre normales. No se observan linfonodos mediastínicos aumentados de tamaño. Esqueleto torácico, presenta imágenes escleróticas compatibles con focos de enostósis en los arcos costales 4to bilaterales y 5to derecho, sin cambios. Nódulo tiroideo hipodenso, sin cambios.

Impresión diagnóstica:
Examen sin signos de diseminación intratorácica. Nódulo tiroideo, sin cambios.